Informe de TC de tórax
Hallazgos: Vía aérea principal permeable. Engrosamiento bronquial. No se observa imágenes de condensación. Algunos nódulos pulmonares derechos de no más de 4 mm. También se observan algunos nódulos pulmonares calcificados, benignos. Opacidades en banda de aspecto atelectásico en língula, lóbulo medio y bibasales. Leve enfisema centroacinar y paraseptal. Algunas bronquiolectasias por tracción, leve retículo y densidades en banda en las bases pulmonares. No se observa panalización. No se observa derrame pericárdico ni pleural. Corazón de tamaño normal. Extensas calcificaciones en arterias coronarias. Cambios de cirugía de revascularización. Grandes vasos mediastínicos de trayecto y calibre normales. Placas calcificadas en arco de la aorta, aorta torácica descendente y en vasos supraaórticos. No se observa linfonodos mediastínicos mayores de 10 mm. Suturas metálicas de esternotomía. Esqueleto torácico sin lesiones de aspecto agresivo.
Impresión diagnóstica: Leve enfisema pulmonar y signos de enfermedad pulmonar difusa leve, con algunos elementos de fibrosis. Pequeños nódulos pulmonares de naturaleza indeterminada. Ateromatosis aortocoronaria. Cambios postquirúrgicos de revascularización miocárdica..